TC de tórax
Hallazgos: Árbol tráqueo-bronquial principal permeable. Grandes vasos mediastínicos de trayecto y calibre normal. Placas calcificadas en la pared aórtica. Pulmones bien insuflados, sin sombras de condensación. Nódulo de 3 mm en el segmento apical del LSD. Superficies pleurales normales No se observa linfonodos mediastínicos aumentados de tamaño. En la región hiliar derecha se observa un linfonodo prominente, que según informe previo no presenta variaciones. Corazón de tamaño normal.
Impresión: Pequeño nódulo pulmonar derecho de naturaleza indeterminada. Linfonodo hiliar derecho prominente que no presentaría cambios según informe de examen anterior